TC DE TÓRAX

HALLAZGOS:
Arteria pulmonar y sus ramas adecuadamente contrastadas. No se observa defecto de llene endoluminales sugerente de trombo-embolismo pulmonar. Tráquea y bronquios principales permeables, de calibre conservado. Impactación mucosa de bronquios segmentarios y subsegmentarios en el lobulo inferior derecho. Parénquima pulmonar de estructura alterada con enfisema centro lobulillar y múltiples áreas de enfisema paraseptal, al que se suma imágenes sugerentes de fibrosis en el lóbulo inferior derecho caracterizado por bronquiolectasias por tracción y probable panal. . Se observa la aparición de numerosas opacidades nodulares bilaterales, el mayor de ellos mide hasta 12 mm. en el segmento basal antero-medial izquierdo. No se observa derrame pleural. Grandes vasos de trayecto conservado. La aorta ascendente mide 28 mm. y la descendente mide 24 mm. El tronco de la arteria pulmonar mide 25 mm. Corazón de tamaño conservado. Pericardio sin alteraciones. No identifico adenopatías mediastínicas, hiliares ni parietales.

IMPRESIÓN:
Examen negativo para trombo-embolismo pulmonar. Opacidades nodulares bilaterales cuya naturaleza no es posible precisar, posiblemente de naturaleza infecciosa. Se sugiere controlar. Enfisema y fibrosis pulmonar combinada. Ateromatosis coronaria.